TC de tórax

Hallazgos:
Vía aérea central permeable. Pulmones poco insuflados, atelectasia pasiva parcial de lóbulos inferiores. Nódulo peribroncovascular en lóbulo inferior derecho de 7 mm (imagen 177) sin cambios significativos. No observo nuevos nódulos pulmonares. Corazón de tamaño normal. Aorta torácica de calibre conservado, con cambios ateromatosos inclusive placas de superficie marcadamente irregular en curvatura menor del arco. No se demostró linfoadenopatías mediastínicas. No hay derrames pleural, ni pericárdico. Lesión lítica ósea dorsal baja, tratada con elementos de fijación metálicos, sin variación.

Impresión diagnóstica:
Control de neoplasia, nódulo pulmonar que permanece estable. Ateromatosis aórtica con placas de alto riesgo del arco. Resto sin cambios.